TC de tórax
Hallazgos: Suturas metálicas esternales. Tráquea y bronquios principales permeables. Enfisema pulmonar asociado a bulas en el ápice derecho. Las condensaciones descritas en examen previo a nivel del pulmón derecho prácticamente han desaparecido. En el hemitórax izquierdo se observa persistencia de atelectasia en el segmento basal posterior y ha aparecido una banda atelectásica a nivel del segmento basal antero medial pequeña. No se observa derrame pleural. Linfonodos mediastínicos sin cambios. Corazón de tamaño normal, ya no se observa derrame pericárdico.
Impresión: Atelectasias segmentarias en el lobulo inferior izquierdo. Regresión del derrame pleural derecho. Resto del examen sin cambios.